HALLAZGOS: Árbol traqueo-bronquial principal permeable, con aplanamiento de la pared posterior de la tráquea. Engrosamiento pleuroparenquimatoso en el segmento apical del lóbulo superior derecho. Tenue patrón en mosaico, asociado a engrosamiento de las paredes bronquiales. No se observan imágenes de condensación ni nódulos pulmonares de aspecto sospechoso. No se observa derrame pleural ni pericárdico. Corazón de tamaño normal. Aumento de calibre del tronco de la arteria pulmonar, mide 39 mm. Ateromatosis aortocoronaria y de vasos supraaórticos, destacando una placa hipodensa irregular en el arco aórtico. No se observan linfonodos mediastínicos mayores de 10 mm. Esqueleto torácico sin lesiones traumáticas ni infiltrativas. Discretos cambios degenerativos de columna dorsal. Pequeña hernia hiatal.
IMPRESIÓN: Tenue patrón en mosaico, podría deberse a enfermedad de la vía aérea. Considerar bronquiolitis constrictiva dentro del diagnóstico diferencial. Dilatación del tronco de la arteria pulmonar. Ateromatosis aortocoronaria y de vasos supraaórticos.